Informe de TC de tórax
Hallazgos: Tráquea y bronquios de calibre normal, permeables. Cambios postquirúrgicos en lóbulo superior derecho,y pequeñas calcificaciones en mediastino anterior, pericardio frénica derecha y clip periesofágicos. Opacidad nodular pulmonar subpleural de 4 mm en lóbulo superior izquierdo, inespecífico. No se identifican otras lesiones nodulares pulmonares ni áreas de condensación. Atelectasias subsegmentarias en lóbulo inferior derecho y língula. No se observa derrame pleural. Pericardio fino. Corazón de tamaño conservado. Calcificaciones en arterias coronarias. Distancia mínima del borde posterior del esternón al VD de 9 mm.. Grandes vasos mediastínicos de calibre normal. Aorta torácica de calibre conservado en todos sus segmentos. En particular no se identifican placas ateromatosas en porción ascendente. Leve cantidad de placas calcificadas en porción sinusal y descendente. Troncos vasculares supraaórticos de configuración habitual con pequeñas placas de ateroma calcificadas en el origen. Pequeña adenopatía de 6 mm en el espacio prevascular, inespecífica. No se identifican linfonodos mediastínicos mayores de 10 mm. Secuelas de fracturas costales izquierdas cabalgadas, con signos de consolidación.
Impresión: Leve ateromatosis aórtica y de vasos supraaórticos, no identificando placas calcificadas en aorta ascendente. Enfermedad ateromatosa de vasos coronarios.